Hallazgos:
Tráquea y bronquios principales permeables, de calibre normal. Parénquima pulmonar de volumen y arquitectura conservados. No observo signos de enfermedad pulmonar intersticial ni áreas de consolidación. Ya no se observa derrame pleural, ni alteraciones en pericardio. Corazón y grandes vasos del mediastino de calibre y trayecto normales.

Impresión diagnóstica:
Sin hallazgos de significado patológico.